Hallazgos:
Pulmones poco insuflados. Opacidades planas de aspecto atelectásico en la base pulmonar derecha. Leve enfisema de distribución centrolobulillar y predominio en lóbulos superiores. No observo derrame pleural. Aorta torácica de calibre normal, permeable, con algunas placas ateromatosas finas parcialmente calcificadas. Puentes aorto coronarios y mamario interno izquierdo. Corazón de tamaño dentro de lo normal. No observo trombos intracavitarios evidentes a esta modalidad de estudio. Pericardio de características normales. Arteria pulmonar de calibre normal. No observo adenopatías mediastínicas. En el parénquima pulmonar no se demostró áreas de condensación.

Impresión:
Leve enfisema. Cardiopatía coronaria operada. Fenómenos atelectásicos en la base pulmonar dereha.